Informe de TC de tórax
Hallazgos: Hipoinsuflación pulmonar. Diafragma ascendido. Tubo traqueal a 36 mm de la carina, bien posicionado. Tráquea y bronquios principales permeables. Ocupación por contenido endoluminal en bronquio lobar y segmentarios del lóbulo inferior izquierdo. Atelectasia lobar inferior izquierda y subsegmentarias del lóbulo inferior derecho. Algunas bandas parenquimatosas de aspecto atelectásico bilaterales en ambos lóbulos superiores y língula. No se observa derrame pleural significativo ni neumotórax. Pericardio fino, sin derrame. Corazón de tamaño normal. Grandes vasos mediastínicos de calibre y trayecto conservado. Troncos vasculares supraaórticos de configuración habitual y calibre normal. No se identifican adenopatías en mediastino. Fracturas no desplazadas de arcos anteriores de la tercera, cuarta y quinta costillas en forma bilateral.
Impresión: Atelectasia bilaterales, con compromiso lobar inferior izquierdo. Escasas secreciones en bronquios lobar y segmentarios izquierdos. Fracturas de arcos costales anteriores bilaterales.